DESCRIPCIÓN DE HALLAZGOS:
Árbol traqueobronquial principal permeable. No han aparecido focos de condensación ni nódulos. Pequeños nódulos pulmonares bilaterales, calcificados, benignos. Bandas atelectásicas en lóbulos inferiores, lingular y lóbulo medio. No se observa derrame pleural ni pericárdico. Corazón con leve dilatación del VD. Ateromatosis coronaria. Grandes vasos mediastínicos de calibre conservado. Ateromatosis aortica. Linfonodos mediastínicos menores de 10 mm. En el esqueleto torácico no se observan lesiones de aspecto destructivas. Hernia diafragmática posterior derecha con contenido adiposo, no complicada.

IMPRESIÓN:
Examen sin evidencia de diseminación torácica de primario conocido. Ateromatosis aórtica y coronaria. Leve dilatación del VD.